TC DE TÓRAX

ANTECEDENTES:
Obs tromboembolismo pulmonar. Obs neumonía.

DESCRIPCIÓN DE HALLAZGOS:
Aumento de calibre de la arteria pulmonar, mide 43 mm en el tronco. En el territorio vascular pulmonar no se observan defectos de llene que sugieran trombos. Corazón aumentado de tamaño. La relación VD - VI es menor de 1. Válvula aórtica protésica. Aorta torácica de trayecto y calibre conservado. Placas de calcio en la pared aórtica y en arterias coronarias. No se observan adenopatías mediastínicas de aumento tamaño linfonodos hiliares. Vía venosa en vena cava superior. Tráquea y bronquios principales permeables. En el parénquima se observan focos de condensación de distribución principalmente central, peribronquial, mayor en el lóbulo superior derecho y escasas opacidades en el pulmón izquierdo. Algunos de estos focos presentan un patrón de perilobulillar. Leve engrosamiento intersticial. Derrame pleural derecho leve a moderado y marginal en el lado izquierdo. Compromiso esclerótico óseo descrito previamente.

IMPRESIÓN:
Sin hallazgos sugerentes tromboembolismo pulmonar. Cardiomegalia. Signos de hipertensión pulmonar y algunos signos de edema intersticial. Derrame pleural bilateral mayor a derecha. Focos de relleno alveolar de predominio en el pulmón derecho que plantean el diagnóstico diferencial con edema alveolar, neumonía en organización y menos probablemente un compromiso inflamatorio-infeccioso.